Tomografía computada de tórax

Hallazgos:
Árbol traqueo-bronquial principal permeable, con secreción mucosa a nivel de tráquea y bronquio principal derecho. Opacidad pleuroparenquimatosa en lóbulo superior derecho, de aspecto secuelar. No observo nódulos pulmonares sospechosos. Leve enfisema paraseptal y centroacinar en lóbulos superiores, con bula de 35 mm en segmento apical de lóbulo superior derecho. Superficie pleural sin alteraciones. Leve derrame pericárdico. Corazón de tamaño normal. Calcificaciones coronarias. Grandes vasos mediastínicos de trayecto y calibre normal. Tronco de la arteria pulmonar mide 20 mm. Adenopatías retrocrurales de hasta 14 mm. Artropatías cervicales inferiores izquierdas, de centro hipodenso, la mayor de 22 mm. Esqueleto torácico sin lesiones destructivas. Secuelas de fracturas costales derechas. Glándula tiroides heterogénea. Engrosamiento parietal concéntrico del esófago distal, inespecífico.

Impresión:
Adenopatías retrocrurales y cervicales inferiores izquierdas. Leve derrame pericárdico. Enfisema pulmonar.